Tomografía computada de tórax
Hallazgos: Árbol tráqueo-bronquial principal permeable. Grandes vasos mediastínicos de trayecto y calibre normal. Opacidad difusa en vidrio esmerilado, con disminución de las condensaciones focales parcheadas con respecto a estudio previo. Neumatoceles de predominio en lóbulos superiores, los de mayor tamaño a derecha. Engrosamiento del intersticio intralobulillar y bronquiolectasias por tracción sugerentes de fibrosis en algunos segmentos pulmonares. Linfonodos mediastínicos discretamente aumentados de tamaño. Corazón de tamaño normal.
Impresión: Control de Neumonia por Pneumocystis Jiroveci con disminución de las opacidades pulmonares.